Tomografía computada de tórax

Hallazgos:
Tráquea y vía aérea principal permeable, de calibre normal. Pulmones de volumen normal, leve enfisema centrolobulillar heterogéneo de predominio en lóbulos superiores, sin cambios. Nódulos de 7 y 8 mm en lóbulo medio (imagen 86,87) sin cambios. Pequeñas imágenes de impactación mucosa bronquial. Superficies pleurales y pericardio sin alteraciones. No se observa derrame pleural. Corazón de tamaño normal. Grandes vasos mediastínicos de trayecto y calibre normales. Escasas placas calcificadas en el cayado aórtico. Linfonodo paratraqueal inferior derecho y paraesofágico inferior izquierdo prominentes, sin cambios. Esqueleto torácico sin lesiones de carácter agresivo.

Impresión:
Nódulos pulmonares estables en tamaño. Enfisema leve.